TC de tórax
Descripción de hallazgos: Árbol tráqueo-bronquial principal permeable. Persisten los numerosos nodulos bilaterales, en mayor número en las regiones inferiores, entre 3 y 11 mm. Algunos de ellos se observan ocupados en el lóbulo inferior derecho. El de mayor tamaño se ubica en el segmento basal posterior del lóbulo inferior derecho. Al comparar con examen anterior no presentan cambios de tamaño y morfología. Áreas parcheadas bilaterales en patrón de mosaico con atrapamiento aéreo. Atelectasia lingular. Grandes vasos mediastínicos de trayecto y calibre normal. El tronco de la arteria pulmonar mide 29 mm. Placas de ateroma calcificado aorto-coronario No se observa derrame pleural ni pericárdico. No se observa linfonodos mediastínicos aumentados de tamaño. Linfonodos calcificados hiliares derechos. Corazón de tamaño aumentado de tamaño a expensas de las cámaras izquierdas. Esqueleto óseo sin evidencia de lesiones destructivas ni infiltrativas. Riñones disminuidos de tamaño, con parénquima adelgazado y calcificaciones parenquimatosas, compatibles con nefropatía crónica.
Impresión diagnóstica: Múltiples nódulos pulmonares bilaterales, sin cambios significativos al comparar con examen anterior. Su evolución y caracteristicas no son típicas de implantes secundarios. Signos de enfermedad de la vía aérea pequeña. Cardiomegalia. Ateromatosis aorto-coronaria.